Tomografía computada de tórax
Descripción de hallazgos: Árbol tráqueo bronquial principal permeable. No se observan condensaciones. Se observan tres nódulos de 4 mm sólidos en el segmento anterior del lóbulo superior en el lóbulo medio y en el segmento superior del lóbulo inferior izquierdo todos de 4 mm. No se observan otros nódulos. No se observan cambios significativos al comparar con estudio anterior. Superficies pleurales y pericardio sin alteraciones. Corazón de tamaño normal. Grandes vasos mediastínicos de trayecto y calibre normales. No se observan linfonodos mediastínicos aumentados de tamaño. Esqueleto torácico sin lesiones traumáticas ni infiltrativas evidentes.
Impresión diagnóstica: Nódulos pulmonares bilaterales de aspecto y comportamiento tomográfico benigno.